TC de tórax

Descripción de hallazgos:
Árbol traqueo bronquial principal permeable. Parénquima pulmonar con patrón en vidrio esmerilado y reticulo fino, de distribución preferente en lóbulos superiores, asociado a bronquiectasias y zonas de fibrosis en regiones apicales. No se observan focos de condensación ni nódulos pulmonares mayores a 3mm. Bandas atelectásicas bibasales. Leve derrame pleural derecho. Grandes vasos mediastínicos de calibre normal. Calcificaciones parietales aórticas y coronarias. Corazón de tamaño normal. Leve derrame pericárdico. Linfonodos mediastínicos menores a 10 mm.

Impresión diagnóstica:
Areas de fibrosis principalmente de lobulos superiores, con patron compatible con secuelas de enfermedad granulomatosa. Ateromatosis calcica aortica y coronaria. Leve derrame pleural derecho.